TC de tórax
Hallazgos: Examen técnicamente adecuado, con buena opacificación de la arteria pulmonar y sus ramas. En relación a segmentos anterior del lóbulo superior derecho y basal lateral del lóbulo inferior ipsilateral se identifica dilatación y pequeños defectos de llene endoluminales centrales compatibles con trombos. Imagen lineal hipodensa en rama arterial pulmonar para el lóbulo inferior derecho, proximal a su segmentación. El tronco de la arteria pulmonar de calibre aumentado, mide 35 mm. Aurícula izquierda de tamaño aumentado. Índice VD/VI menor a 1. Presencia de bandas atelectásicas en relación a los lóbulos inferiores. Nódulo sólido de 4 mm en el segmento superior del lóbulo inferior derecho. Derrame pleural laminar bilateral. Pericardio sin alteraciones. Placas ateromatosas aórticas, algunas de ellas calcificadas. En el lóbulo izquierdo de la glándula tiroides se identifican 4 nódulos hipodensos el mayor de ellos mide 13 mm, presenta algunas calcificaciones en su interior y se extiende al mediastino superior. No se observa lesiones óseas traumáticas ni destructivas en estas proyecciones. Incurvación escoliótica de columna dorsal de convexidad izquierda.
Impresión: Signos de tromboembolismo pulmonar agudo derecho. Dilatación de la arteria pulmonar, sugerente de hipertensión pulmonar, hallazgo que puede traducir sobrecarga ventricular derecha. Imagen lineal en rama arterial pulmonar del LID, que pudiera corresponder a trombo crónico. Pequeño nódulo pulmonar en el lóbulo inferior derecho, inespecífico. Nódulos tiroideos, de estimarse clínicamente, pueden caracterizarse de mejor manera con estudio ecográfico.